INFORME DE TC DE TÓRAX
DESCRIPCIÓN DE HALLAZGOS: Árbol tráqueo-bronquial principal permeable. Grandes vasos mediastínicos de trayecto y calibre normal. Pulmones bien hipoinsuflados. Múltiples opacidades bilaterales en vidrio esmerilado dadas problablemente por la hipoinsuflación. Opacidad focal basal izquierda redondeada que puede corresponder a un foco infeccioso. No se observa derrame pleural. No se observa linfonodos mediastínicos aumentados de tamaño. Placas ateromatosas calcificadas en aorta. Corazón de tamaño normal. Sonda transesofágica en lumen gástrico.
IMPRESIÓN: Opacidad focal basal izquierda que puede corresponder a un foco infeccioso.